Informe de TC de tórax
Hallazgos: Árbol tráqueo-bronquial principal permeable. Se identifica opacidades nodulares en vidrio esmerilado de distribución centrolobulillar en ambos campos, de predilección periférica, varias confluentes especialmente en el lóbulo inferior izquierdo. Pequeños focos de relleno alveolar en el segmento apicoposterior de lóbulo superior izquierdo y basal anteromedial del lóbulo inferior izquierdo. Superficies pleurales y pericardio sin alteraciones. Leve cantidad de líquido pericárdico. Corazón de tamaño normal. Grandes vasos mediastínicos de morfología y calibre conservado. No se observa linfonodos mediastínicos aumentados de tamaño. Esqueleto torácico sin alteraciones.
Impresión: Opacidades en vidrio esmerilado bilaterales y pequeños focos de relleno alveolar izquierdos, compatible con compromiso inflamatorio - infeccioso.